TC de tórax
Antecedentes clínicos: Neumonía versus insuficiencia cardíaca.
Hallazgos: Vía aérea principal permeable. Leve dilatación bronquial cilíndrica en el lóbulo inferior izquierdo. Pequeños focos de condensación periféricos y peribroncovasculares múltiples, que comprometen todos los lóbulos pulmonares, algo mayores a izquierda. No se observa derrame pleural ni pericárdico. Corazón de tamaño normal. Calcificaciones coronarias. Grandes vasos mediastínicos de calibre normal. No se observa adenopatías. Sin lesiones óseas de carácter agresivo. Acuñamiento anterior del cuerpo vertebral T12.
Impresión diagnóstica: Hallazgos compatibles con neumonía multifocal. Ateromatosis coronaria.